Informe de TC de tórax
Descripción de hallazgos: Se logra adecuado contraste a nivel de arteria pulmonar y ramas segmentarias. No se observan defectos de llene sugerentes de trombos. Arteria pulmonar a nivel de la bifurcación de calibre aumentado, mide hasta 37 mm. Cámaras cardiacas de tamaño normal, sin desviación de septo y con relación VD/VI menor a 1. Árbol tráqueo-bronquial principal permeable. Pulmones hipoinsuflados, con condensaciones basales bilaterales mayor a derecha de aspecto atelectásico, opacidad en vidrio esmerilado en ambos campos pulmonares, engrosamientos de paredes bronquiales y septal, de predominio basal. Leve enfisema centrilobulillar en lóbulos superiores. Derrame pleural moderado a derecha. Numerosos linfonodos mediastínicos paratraqueales, subcarinales y en ambos hilios, de menos de 10 mm. Calcificaciones del arco aortico y arterias coronarias.
Impresión diagnóstica: Examen negativo para tromboembolismo pulmonar. Signos de hipertensión pulmonar. Signos de edema pulmonar intersticial. Ateromatosis aortica y coronaria.